TC de tórax
Descripción de hallazgos: Árbol traqueo-bronquial principal permeable. Pulmones adecuadamente insuflados, sin imágenes de condensación ni nódulos sospechosos. Superficies pleurales y pericardio sin alteraciones. Corazón de tamaño normal. Calcificaciones extensas en el trayecto de las arterias coronarias. Grandes vasos mediastínicos de trayecto y calibre normales. Ateromatosis aórtica difusa, con placas parcialmente calcificadas, algunas de superficie irregular. No se observa linfonodos mediastínicos aumentados de tamaño. Pequeños nódulos tiroideos bilaterales hipodensos de hasta 10 mm. Pequeña hernia hiatal por deslizamiento. Esqueleto torácico sin lesiones. Lesión focal hepática hipodensa en el segmento IVa de 21 mm.
Impresión diagnóstica: Ateromatosis aórtica y coronaria. Hernia hiatal. Pequeños nódulos tiroideos.